Tomografía computada de tórax

Hallazgos:
Árbol traqueo-bronquial principal permeable. Sin imágenes de condensación. Nódulo de 4 mm en el segmento basal lateral del lóbulo inferior izquierdo (imagen 220), sin cambios. Algunos pequeños nódulos pulmonares calcificados bilaterales, benignos, sin cambios. Superficies pleural y pericárdica sin alteraciones. Corazón aumentado de tamaño a expensas de las aurículas. Ateromatosis calcificada aortocoronaria y del origen de la arteria subclavia izquierda. Vena yugular interna izquierda de menor calibre, sin variaciones, con aspecto de trombosis crónica. El resto de los vasos mediastínicos son de calibre y trayecto normales. No se observa linfonodos mediastínicos aumentados de tamaño. Esqueleto torácico sin lesiones traumáticas ni infiltrativas evidentes. Cambios degenerativos en columna dorsal y articulaciones glenohumerales.

Impresión:
Nódulo pulmonar izquierdo sin variaciones. Ateromatosis aortocoronaria y de la arteria subclavia izquierda. Cardiomegalia.